Hallazgos: Vía aérea central principal permeable. En campo pulmonar derecho se aprecian imágenes de consolidación - atelectasia, discreto vidrio esmerilado y leve engrosamiento liso de los septos, en relación al derrame pleural, con mayor compromiso de los segmentos posterior de LSD, medial y lateral del LM y en segmentos superior y basales posterior y medial del LID. El parénquima pulmonar atelectasiado impresiona realzar en forma homogénea, no identificando focos de hipodensidad. No se identifican focos de condensación de aspecto inflamatorio infeccioso en el parénquima insuflado. Moderados a severo derrame pleural derecho de densidad líquida. Si bien existe un pequeño lóculo paramediastínico anterior de 14 mm de espesor hacia la base pulmonar, el resto del derrame pleural no muestra signos de organización. Se asocia realce y engrosamiento liso y difuso de la pleura, no identificando áreas nodulares categóricas. Campo pulmonar izquierdo sin alteraciones. Grandes vasos mediastínicos de calibre y trayecto conservados. Corazón de tamaño normal. No se observa derrame pericárdico. Linfonodos mediastínicos menores de 10 mm. Esqueleto torácico sin lesiones agresivas.
Impresión: Moderado a severo derrame pleural derecho, con imagen sugerente de un pequeño lóculo paramediastínico hacia la base. Imágenes de consolidación del pulmón derecho asociadas al derrame según lo descrito, posiblemente atelectásicas.